TC de tórax

Hallazgos:
Árbol tráqueo-bronquial principal permeable. Grandes vasos mediastínicos de trayecto y calibre normal. Pulmones bien insuflados, sin imágenes de condensación. Cuatro nódulos pulmonares en el lóbulo superior derecho, no mayores de 3 mm Nódulo de 2 mm en el segmento lateral del lóbulo medio. Nódulo de 2 mm en el segmento apicoposterior del lóbulo superior izquierdo. No se observa derrame pleural. Linfonodos mediastínicos de tamaño y morfología habitual. Corazón de tamaño normal.

Impresión diagnóstica:
Pequeños nódulos pulmonares de naturaleza indeterminada.